Informe de TC de tórax
Hallazgos: Árbol traqueo bronquial principal de calibre conservado y permeable. Múltiples áreas parcheadas en vidrio esmerilado, que predominan en los dos tercios superiores de ambos campos pulmonares, de distribución subpleural y peribroncovascular principalmente, con engrosamientos septales perilobulillares. No se identifica derrame pleural ni neumotórax. Aorta torácica, tronco de arteria pulmonar y grandes troncos arteriales supraaórticos de calibre normal y permeables. Corazón de tamaño normal, sin derrame pericárdico. No se observan adenopatías mediastínicas.
Impresión: Áreas parcheadas bilaterales de consolidación en vidrio esmerilado, considerar dentro de las posibilidades diagnosticas neumonia viral u otro agente oportunista. Por la distribución periférica de las alteraciones cabe plantear también la posibilidad de una neumonia organizada criptogenica o post infecciosa.